Hallazgos:
Vía aérea principal permeable. Se describe en examen previo zona de vidrio esmerilado en el segmento posterior del lóbulo superior derecho el cual ha desaparecido. Nódulo de 5 mm en el segmento posterior del lóbulo superior derecho de igual tamaño, mide 4,5 mm. Se observan otros nódulos bilaterales, también sin variaciones. Bandas cicatriciales asociado a calcificaciones gruesas en el segmento ápico-posterior del lóbulo superior izquierdo de similares características que en estudio previo. No se observa derrame pleural ni neumotórax. Linfonodo calcificado en el grupo III de la vena yugular interna derecha que mide 14 mm. No se observan linfonodos mediastínicos aumentados de tamaño. Corazón de tamaño normal. Pericardio sin alteraciones. Vasos principales conservados con ateromatosis aórtica. Cambios degenerativos de la columna dorsolumbar. Signos de espondilosis y fenómenos de vacío en varios discos intervertebrales. Fractura costal derecha con signos de consolidación.

Impresión:
Regresión de los focos de vidrio esmerilado descritos previamente. Nódulos pulmonares sin cambios. Bandas retráctiles en el segmento ápico-posterior del lóbulo superior izquierdo sin cambios respecto a estudio previo. Ateromatosis aórtica.